Hallazgos:
Traquea y bronquios principales permeables. Campos pulmonares bien expandidos. Opacidades en vidrio esmerilado en segmentos posteriores del lóbulo superior derecho e inferiores. Arteria pulmonar aumentada de calibre, mide 3,3 cm de diámetro en el tronco. No hay defectos de llene sugerentes de tromboembolismo. No se observa derrame pleural. Corazón presenta aumento de tamaño de las cavidades derechas mayor a nivel auricular. Derrame pericardico de leve cuantia. Venas suprahepáticas con reflujo de contraste en fase arterial sugerente de insuficiencia cardiaca. Marcapaso pectoral izquierdo.

Impresión diagnóstica:
Sin signos de TEP. Cardiomegalia derecha con signos de hipertensión pulmonar e insuficiencia cardiaca derecha. Derrame pericardico. Opacidades parenquimatosas bilaterales.